TC DE TÓRAX

DESCRIPCIÓN DE HALLAZGOS:
Tráquea y bronquios principales permeables. No se observan imágenes de condensación ni nódulos sospechosos. Finas bandas atelectásicas basales izquierdas. Pericardio y superficies pleurales sin alteraciones. Grandes vasos mediastínicos de calibre y trayecto con observados. Corazón de tamaño normal. No se identifican adenopatías mediastínicas ni axilares. Algunos linfonodos paraaórticos en ligamento pulmonar de hasta 7 mm. Fracturas costales antiguas, con algunos signos de consolidación y formación de callo óseo en el 6° arco costal anterior derecho y en los arcos anterolaterales 4°,5° ° izquierdos. Fractura costal antigua con signos de consolidación en el sexto arco costal izquierdo. No se identifican procesos expansivos evidentes en el esqueleto torácico. En segmentos visibles del abdomen se identifica marcada esteatosis hepática difusa.

IMPRESIÓN:
Fracturas de aspecto antiguo de los arcos costales derecho e izquierdos según lo descrito. Esteatosis hepática.